DESCRIPCIÓN DE HALLAZGOS: Árbol traqueo-bronquial principal permeable. Atelectasia del lóbulo inferior de los segmentos apicoposterior y lingular inferior del lóbulo superior del pulmón izquierdo. Vidrio esmerilado en la zona declive de los segmentos posteriores del lóbulo inferior y superior derechos. No se identifican imágenes de condensación ni nódulos pulmonares mayores de 5 mm de diámetro. Derrame pleural severo izquierdo. Pericardio sin alteraciones. Corazón aumentado de tamaño a expensas de las cavidades izquierdas. Foco de la arteria pulmonar de 31 mm de diámetro. Resto de los grandes vasos mediastínicos de calibre normal. No se observan linfonodos mediastínicos aumentados de tamaño. Esqueleto torácico con cambios degenerativos, sin lesiones traumáticas ni infiltrativas evidentes.
IMPRESIÓN DIAGNÓSTICA: Severo derrame pleural izquierdo, el que produce atelectasias del lóbulo inferior izquierdo en los segmentos ápicoposterior y lingular inferior del lóbulo superior izquierdo. cardiomegalia. Dilatación de la arteria pulmonar que puede estar en contexto de hipertensión pulmonar.